Hallazgos: Árbol traqueo-bronquial principal permeable. . Cisura accesoria con lóbulo de la ácigos como variante anatómica. Leve enfisema paraseptal y centrolobulillar no confluente de predominio en lóbulos superiores. Leve engrosamiento bronquial difuso y tenue patrón de atenuación en mosaico, esto último más evidente hacia los lóbulos inferiores. Atelectasias subsegmentarias basales derechas y algunas pequeñas opacidades en vidrio esmerilado en el aspecto posterior de ambos lóbulos inferiores, que desaparecen con el prono, también atelectásicas. Pequeño nódulo pulmonar de 3 mm en el segmento apical del lóbulo superior derecho (imagen 44) Pequeños nódulos pulmonares de hasta 3 mm en el lóbulo superior izquierdo, con uno de ellos con centro radiolúcido (imágenes 47,75 y 84). Grandes vasos mediastínicos de trayecto y calibre normales. No se identifica derrame pleural ni pericárdico. Corazón de tamaño normal. No se observa linfonodos mediastínicos mayores de 10 mm. Esqueleto torácico sin lesiones traumáticas ni destructivas evidentes.
Impresión diagnóstica: Enfisema pulmonar leve y signos de atrapamiento aéreo, posiblemente por compromiso inflamatorio de la vía aérea pequeña en contexto de hábito tabáquico. Pequeños nódulos pulmonares bilaterales de naturaleza indeterminada.